Tomografía computada de tórax

Hallazgos:
Vía aérea principal permeable. Múltiples focos de condensación y vidrio esmerilado de predominio periférico en lóbulos inferiores, asociado engrosamiento septal liso. No identifico nódulos sospechosos. Nódulo con patrón de calcificación benigno en segmento medial del lóbulo medio. No se identifica derrame pleural ni neumotórax. Corazón de tamaño normal. No se identifica derrame pericárdico. Grandes vasos mediastínicos de trayecto y calibre normales. Adenopatía paratraqueal superior derecha de 11 mm. Esqueleto torácico sin lesiones de aspecto agresivo.

Impresión diagnóstica:
Neumonía multifocal con patrón altamente sugerentes de COVID-19. Adenopatía paratraqueal superior derecha, inespecífica.